INFORME DE TC DE TÓRAX
HALLAZGOS: Árbol tráqueo bronquial principal permeable. Parénquima pulmonar sin imágenes de condensación. Tenue nódulo en vidrio esmerilado de 4 mm en el segmento apical derecho (imagen 52), sin cambios. Pequeños nódulos pulmonares de 2 mm. en el segmento superior del lóbulo inferior derecho (imagen 90) y basal lateral del lóbulo inferior izquierdo (imagen 133), sin cambios Corazón de tamaño normal. No se observa derrame pericárdico Grandes vasos mediastínicos de trayecto y calibre normales. No se observan linfonodos mediastínicos aumentados de tamaño. Tiroides de aspecto heterogéneo con algunos focos hipodensos bilaterales. Esqueleto torácico sin evidencias de lesión ósea destructiva. Pectus caruinatum. Nódulo mamario derecho de 7 mm, sin cambios.
IMPRESIÓN DIAGNÓSTICA: Nódulos pulmonares bilaterales de aspecto indeterminado, sin variaciones. Pectus carinatum. Nódulo mamario derecho inespecífico.